Informe de TC de tórax
Descripción de hallazgos: Se logra adecuado contraste a nivel de arteria pulmonar y ramas segmentarias. No se observan defectos de llene sugerentes de trombos. Arteria pulmonar a nivel de la bifurcación de calibre normal. Cámaras cardiacas de tamaño normal, sin desviación de septo y con relación VD/VI menor a 1. Árbol tráqueo-bronquial principal permeable. Grandes vasos mediastínicos de trayecto y calibre normal. Enfisema pulmonar leve. Se observan algunas bandas atelectásicas subsegmentarias basales bilaterales. Nódulo de 6 mm ubicado en segmento superior del lóbulo inferior izquierdo, de naturaleza indeterminada. No se observa derrame pleural ni neumotórax. No se observa linfonodos mediastínicos aumentados de tamaño.
Impresión diagnóstica: Examen negativo para tromboembolismo pulmonar. Enfisema Pulmonar. Nódulo pulmonar LII de naturaleza indeterminada.